Descripción de hallazgos: Vía aérea principal permeable. No se observa focos de condensación ni nódulos mayores de 4 mm. No se observa derrame pleural ni neumotórax. Grandes vasos mediastínicos de calibre conservado, con algunas placas de ateroma parietales calcificadas aórticas y en tronco supra aórticos. Corazón de tamaño conservado. Linfonodos mediastínicos de tamaño normal. Aumento de tamaño y disminución difusa de la densidad hepática.
Impresión: Ateromatosis cálcica aórtica de tronco supra aórticos. Esteatosis hepática difusa severa.